TC DE TÓRAX

HALLAZGOS:
Artefacto de movimiento que limita parcialmente el estudio. Árbol traqueo-bronquial principal permeable. Pulmones hipoinsuflados. No se identifican focos de condensación. Persisten los dos nódulos sólidos de similar tamaño en los segmentos lateral del lóbulo medio y anterior del lóbulo superior izquierdo respectivamente (imagen 94 y140). No observo nuevos nódulos pulmonares. Leve derrame pleural bilateral asociado a atelectasias basales pasivas. Corazón de tamaño normal. No se observa derrame pericárdico. Grandes vasos mediastínicos trayecto y calibre conservados. Ateromatosis aórtica. No se identifican linfonodos mediastínicos mayores de 10 mm. Esqueleto óseo torácico sin lesiones óseas de aspecto agresivo.

IMPRESIÓN DIAGNÓSTICA:
Nódulos pulmonares conocidos sin cambios. Ateromatosis aórtica.